TOMOGRAFÍA COMPUTADA DE TÓRAX

DESCRIPCIÓN DE HALLAZGOS:
Aorta torácica de calibre y trayecto conservado en todos sus segmentos, sin engrosamientos parietales, áreas de estenosis, trombos, dilataciones aneurismáticas ni signos de disección. Mínima placa ateromatosa calcificada en pared de arco aórtico. Normal nacimiento y calibre de vasos supraaórticos. No se observan defectos de llene en el árbol arterial pulmonar compatibles con trombos. Tronco de la arteria pulmonar de calibre normal, mide 25mm de diámetro. Cámaras cardiacas de tamaño conservado, con relación VD/VI < 1. Grandes vasos venosos mediastínicos sin alteraciones. Catéter venoso yugular derecho con extremo en vena cava inferior. No se observan linfonodos mediastínicos aumentados de tamaño. Superficies pleurales y pericardio sin alteraciones. Árbol traqueo-bronquial principal permeable. Pulmones sin imágenes de condensación ni nódulos sospechosos, con opacidades en vidrio esmerilado que comprometen en forma difusa las porciones posteriores de ambos lóbulos inferiores, de aspecto hipoventilatorio. Esqueleto torácico sin lesiones de aspecto agresivo. Sonda enteral transcurriendo por esófago torácico, con extremo a nivel del duodeno.

IMPRESIÓN:
AngioTAC de tórax sin hallazgos sugerentes de vasculitis.